TC de tórax
Descripción de hallazgos: Examen técnicamente adecuado, con buena opacificación de la arteria pulmonar y sus ramas. No se observan defectos de llene endovasculares en el árbol arterial pulmonar compatibles con trombos. Tronco de la arteria pulmonar de 24 mm de diámetro. Relación VD/VI < 1. Ambos valores en rango normal. Grandes vasos mediastínicos sin alteraciones. No se observan linfonodos mediastínicos aumentados de tamaño. Corazón de tamaño normal. Superficies pleurales y pericardio sin alteraciones. Árbol traqueo-bronquial principal permeable. Pulmones sin imágenes de condensación ni nódulos mayores a 4 mm. Discreta opacidad en vidrio esmerilado en el segmento posterior del LID, inespecífica. Pequeñas bandas atelectásicas basales izquierdas, lingulares y en el LM. Esqueleto torácico sin lesiones. Incidentalmente se observa un nódulo tiroideo izquierdo hipodenso de 11 mm.
Impresión diagnóstica: Examen sin evidencias de tromboembolismo pulmonar.